TC de tórax
Hallazgos: Examen pulmonar con artefactos por movimiento respiratorio. Árbol traqueo-bronquial principal permeable. Múltiples opacidades nodulares multifocales bilaterales, algunas de ellas en vidrio esmerilado que asociado a focos de relleno alveolar en el lóbulo superior e inferior izquierdo. No se observa derrame pleural. No se observa derrame pericárdico. Corazón de tamaño normal. Grandes vasos mediastínicos de trayecto y calibre normal. Ateromatosis cálcica aorta y de vasos supraaórticos. Calcificaciones coronarias. Vasos periesofágicos prominentes. No se observan en ambas mediastínicas aumentadas de tamaño. Esqueleto torácico sin lesiones traumáticas ni destructivas.
Impresión: Opacidades nodulares multifocales bilaterales y focos de relleno alveolar que pueden ser de origen inflamatorio- infeccioso. Ateromatosis cálcica aorto coronario y de vasos supraaórticos.